Tomografía computada de tórax

Descripción de hallazgos:
Adecuada opacificación del tronco de la arteria pulmonar y sus ramas principales. No se identifican defectos de llenado intraluminales de las arterias pulmonares hasta las ramas segmentarias. Arteria pulmonar de calibre normal. Corazón de tamaño normal con leve derrame pericardio. Relación VD/VI inferior a 1. Árbol tráqueo-bronquial principal permeable. Grandes vasos mediastínicos de trayecto y calibre normal. Pulmones regularmente insuflados, sin nódulos. Moderado derrame pleural basal bilateral de predominio izquierdo con condensación de los segmentos basales izquierdos. No se observa linfonodos mediastínicos aumentados de tamaño.

Impresión:
Examen negativo para Tromboembolismo Pulmonar. Derrame pleural bilateral mayor a izquierda. Condensación de segmentos inferiores del lóbulo inferior izquierdo. Leve derrame pericardico